TC de tórax

Descripción de hallazgos:
Vía aérea principal permeable. No se observa focos de condensación. Atelectasia subsegmentaria anterior en el lóbulo superior derecho. Nódulo sólido de 7 mm en segmento anterior del lóbulo superior derecho (imagen 84). No se observa derrame pleural. Grandes vasos del mediastino de trayecto y calibre conservado. Corazón de tamaño normal. Linfonodos mediastínicos de tamaño normal. Esqueleto torácico sin lesiones destructivas. Secuelas de fractura en arcos costales anteriores izquierdos.

Impresión diagnóstica:
Nódulo pulmonar derecho de naturaleza indeterminada.